TC DE TÓRAX
ANTECEDENTES: Neoplasia renal derecha. Etapificación.
HALLAZGOS: Tráquea y bronquios permeables. No se observan focos de condensación ni nódulos sospechosos. No se observa derrame pleural. Arteria pulmonar de calibre conservado. Aorta torácica de trayecto y calibre normal. No se observan adenopatías mediastínicas o hiliares. Linfonodos cervicales inferiores y axilares normales. Estructura ósea sin lesiones destructivas o infiltrativas.
IMPRESIÓN: Examen sin hallazgos sugerentes diseminación en el tórax.